DESCRIPCIÓN DE HALLAZGOS: Tráquea y bronquios principales permeables. Opacidades en vidrio esmerilado de distribución parcheada y bilateral con predominio peribroncovascular y en lóbulos inferiores, asociada a engrosamiento septal liso, también mayor en los lóbulos inferiores. Foco de vidrio esmerilado confluente en el segmento anterior del lóbulo superior derecho. Atelectasias subsegmentarias en lóbulo medio, língula y lóbulos inferiores. No se observa nódulos sospechosos. Derrame pleural laminar bilateral y mínimo derrame pericárdico. Catéter venoso central derecho con su extremo distal insinuado en aurícula derecha. Marcapaso bicameral con electrodos continuos y sus extremos distales en aurícula derecha y ventrículo derecho. Corazón aumentado de tamaño. Aorta elongada con pequeñas calcificaciones en arco aórtico. Arteria pulmonar aumentada de tamaño (33 mm). Resto de los grandes vasos mediastínicos de trayecto y calibre normales. No se observa linfonodos mediastínicos mayor de 10 mm. Linfonodo retrocrural derecho de 6 mm. Esqueleto torácico sin lesiones traumáticas ni infiltrativas. Calcificación de 2 mm en mama izquierda. Calcificaciones en el bazo. Quiste renal izquierdo. Salientes de perfil compatible con divertículos en colon descendente.
IMPRESIÓN: Foco de vidrio esmerilado en el lóbulo superior derecho, que puede ser de origen inflamatorio-infeccioso. Signos de edema pulmonar. Derrame pleural bilateral y pericárdico laminar. Arteria pulmonar de tamaño aumentado. Cardiomegalia. Ateromatosis cálcica de aorta.